TOMOGRAFÍA COMPUTADA DE TÓRAX
DESCRIPCIÓN DE HALLAZGOS: Árbol tráqueo-bronquial principal permeable. Grandes vasos mediastínicos de trayecto y calibre normal. Pulmones bien insuflados, Banda atelectasica basal posterior izquierda y subsegmentarias del segmento medial del LMD y en lingula. Leve derrame pleural bilateral de predominio a izquierda. Leve engrosamiento parietal pericardico. No se observa linfonodos mediastínicos aumentados de tamaño. Corazón de tamaño normal. Calcificación de arteria descendente anterior.
IMPRESIÓN: Leve derrame pleural bilateral asociado a leve engrosamiento pericardico. Atelectasias subsegmentarias en LII, língula y LMD.